INFORME DE TC DE TÓRAX
HALLAZGOS: Árbol traqueobronquial principal permeable. No se identifica imagen de condensación. Atelectasias subsegmentarias basales bilaterales. Nódulo peribroncovascular del segmento basal anteromedial izquierdo sin variación significativa, mide 7 mm (imagen 224). Estabilidad en el tamaño del nódulo sólido del segmento superior del lóbulo inferior derecho, mide 6 mm. (Imagen 198). Líquido laminar pleural asociado a atelectasia basal posterior izquierda residual, sin cambios. No se observa derrame pericárdico. Corazón de tamaño normal. Grandes vasos mediastínicos permeables. Cambios postquirúrgicos de reemplazo valvular aórtico y de aorta ascendente. Flap de disección residual conocido del arco y de aorta descendente, con extensión hacia el tronco arterial braquiocefálico, carótida común derecha y arteria subclavia izquierda, con ambos lúmenes permeables en troncos supraaórticos. En este control se aprecia leve mayor trombosis parcial del falso lumen en aorta torácica en su tercio medio. Numerosos pequeñas sitios de reentrada en aorta torácica, que no han cambiado significativamente. En el diámetro máximo del segmento comprometido por la disección a nivel torácico es de 40,5 mm. Arterias coronarias con origen permeable desde la porción tubular, con algunas calcificaciones. No se identifican linfonodos mediastínicos mayores de 10 mm. Esqueleto torácico sin lesiones infiltrativas. Alambres de esternotomía continuos. Reservorio de quimioterapia en pared torácica anterosuperior derecha con catéter venoso con extremo distal en vena cava superior.
IMPRESIÓN: Estabilidad de los nódulos pulmonares en seguimiento. Cambios postquirúrgicos de disección aórtica operada con reemplazo valvular aórtico y de aorta ascendente, con disección residual en arco y aorta toracoabdominal, con extensión a troncos supraaórticos según lo descrito.